TC DE TÓRAX
HALLAZGOS: Árbol traqueo-bronquial principal permeable, con leve dilatación de los bronquios basales, sin cambios. Secuelas pleuro-pulmonares en el ápice pulmonar izquierdo. Similar extensión del enfisema paraseptal y centrolobulillar, con bula en el segmento apical derecho. Aumento de tamaño y número de los nódulos previamente descritos. Se identifica nuevos pequeños nódulos sólidos (imágenes 124, 132, 171, 272, 276). El de mayor tamaño de 6 mm en el segmento basal lateral del lóbulo inferior derecho (imagen 292). Aumento de tamaño de los nódulos del segmento basal lateral del LID (imagen 264), mide 3 mm (previamente 1,5), del segmento basal posterior (imagen 297), mide 6 mm (previamente 3 mm) del lóbulo inferior derecho y del segmento lateral del lóbulo medio (imagen 230), mide 6 mm (previamente 4 mm). Ha aparecido un nódulo sólido endobronquial en el segmento apical del lóbulo superior derecho de 9 mm. No se aprecian imágenes de condensación, derrame pleural ni neumotórax. Corazón de tamaño normal. Superficie pericárdica sin alteraciones. Grandes vasos mediastínicos de trayecto y calibre normales. Ateromatosis aórtica. Pequeña adenopatía retrocrural derecha a 6 mm (previo 4 mm). No se observa otros linfonodos mediastínicos aumentados de tamaño. Esqueleto torácico sin lesiones traumáticas ni infiltrativas evidentes. Nódulo de 19 mm en el tejido celular subcutáneo anterior al cartílago tiroides, sin cambios.
IMPRESIÓN DIAGNÓSTICA: Aumento de tamaño y número de los nódulos pulmonares bilaterales. Pequeña adenopatía retrocrural derecha. Leve a moderado enfisema pulmonar. Resto del examen sin cambios significativos.